TC de tórax
Hallazgos: Adecuado contraste de arteria pulmonar y ramas segmentarias. No se observan defectos de llene sugerentes de trombos. Arteria pulmonar a nivel de la bifurcación de calibre normal, mide 20 mm. Cámaras cardiacas de tamaño normal, sin desviación de septo y con relación VD/VI menor a 1. Árbol tráqueo-bronquial principal permeable. Aorta toracica de trayecto y calibre normal. Pulmones bien insuflados, sin imágenes de condensación ni nódulos. No se observa derrame pleural. No se observa linfonodos mediastínicos aumentados de tamaño. Imagen focal hipodensa hepatica izquierda de 6 mm. Fractura esternal sin evidencias de consolidación osea, fracturas costales multiples consolidadas. Ascenso del hemidiafragma derecho.
Impresión diagnóstica: Examen sin evidencias de tromboembolismo pulmonar.